Hallazgos: Árbol tráqueo-bronquial principal permeable. Grandes vasos mediastínicos de trayecto normal. Diámetro de aorta ascendente de 40 mm. Calibre de arteria pulmonar normal. Adenopatías pretraqueales, paratraqueales de hasta 11 mm, subcarinal de 17 mm, en hilio derecho de 11 mm y axilares bilaterales la mayos de 15 mm. Pulmones bien insuflados. Se observan focos de relleno alveolar peribronquial multilobares de predominio en lóbulo inferior izquierdo donde se hacen confluentes formando condensación lobular, con zonas de excavación. . Leve derrame pleural izquierdo encapsulado. Leve enfisema centrolobar. Corazón de tamaño normal. Fractura glenoides a derecha.
Impresión: Hallazgos descritos en parénquima pulmonar con compatibles con neumonia multilobar excavada. Dentro del diagnóstico diferencial conciderar adenocarcinoma mucinoso (ex Bronquiolo-alveolar), dado antecedentes clínicos. Se sugiere controlar. Derrame pleural leve.